TOMOGRAFÍA COMPUTADA DE TÓRAX
DESCRIPCIÓN DE HALLAZGOS: Arbol traqueobronquial permeable. Grandes vasos de calibre y trayecto habitual. La arteria aorta ascendente mide 32 mm, la arteria pulmonar mide 25 mm y la arteria aorta descendente mide 26 mm a nivel de la carina. Pulmones bien insuflados, no se observan condensaciones ni masas. Nódulo en el segmento lingular superior izquierdo de 4 mm, calcificado. Nódulo en el segmento posterior del lóbulo superior izquierdo de 2 mm, calcificado Nódulo de 2 mm en el segmento singular inferior de 2mm, calcificado. Existen otros dos nódulos solidos en el lóbulo medio, que no han cambiado con respecto a examen previo. No se observa neumotórax ni derrame pleural. Corazón de tamaño normal. No se observan linfonodos mediastínicos mayores de 10 mm. No se observan lesiones óseas
IMPRESIÓN: Nódulos sólidos del lóbulo medio sin cambios con respecto a examenes previos dede 2010, por lo que son de comportamiento benigno. Nodulos calcificados de naturaleza benigna.